Tomografía computada de tórax
Hallazgos: Tubo endotraqueal bien situado. Vía aérea principal permeable, secreciones en el bronquio principal izquierdo. Disminución de tamaño y densidad de la mayoría de los nódulos parenquimatosas, como también del halo en vidrio esmerilado. Algunos nódulos se han resuelto completamente, del resto la mayoría se ha cavitado con contenido aéreo y algunos presentan contenido líquido. Atelectasia parcial de los segmentos basales de los lóbulos inferiores. También se han resuelto los signos de edema pulmonar. Disminución del derrame pleural bilateral, actualmente leve. Arteria pulmonar de calibre conservado, mide 29 mm. Restantes grandes vasos mediastínicos sin alteraciones. Corazón de tamaño normal. No se observa derrame pericárdico. Sonda enteral a través del esófago con extremo distal en estómago. No se observan linfonodos aumentado de tamaño. Catéter venoso central derecho con extremo distal en vena cava superior. Esqueleto torácico sin lesiones.
Impresión diagnóstica: Disminución del compromiso nodular pulmonar bilateral compatible con embolias sépticas.. Disminución del derrame bilateral, actualmente leve.